HALLAZGOS: Tráquea y bronquios fuentes permeables. Leve dilatación de la tráquea proximal. Engrosamiento de las paredes bronquiales bilateral. Atelectasia completa del lóbulo superior derecho, asociada a algunas bronquiectasias, de aspecto cicatricial. Bronquiectasias y bronquioloectasias en las regiones inferiores cilíndricas y quísticas bilaterales. Algunas imágenes de impactación mucosa de la vía aérea. Atenuacion en mosaico del parénquima con zonas de menor atenuación y vascularización. Opacidades parenquimatosas nodulares centrolobulillares en el lóbulo superior izquierdo, língula y lóbulos inferiores, varias de ellas con morfología de árbol en brote. Granulomas calcificados en los lóbulos inferiores. No se observa derrame pleural ni neumotórax. Grandes vasos mediastínicos de calibre y trayecto conservados. Corazón de tamaño normal. Linfonodos mediastínicos paratraqueales inferiores bilaterales, subcarinales e hiliares derechos de hasta 11 mm. Nódulo sólido ovalado en el mediastino anterior, de aproximadamente 22 x 8 mm. de contornos bien definidos, homogéneo, sin alteración del tejido circundante, de aspecto no agresivo. Alambres de cerclaje esternales continuos.
IMPRESIÓN: Bronquiectasias bilaterales y signos obstructivos de la vía aérea. Hallazgos compatibles con bronquiolitis infecciosa. Atelectasia de aspecto cicatricial del lóbulo superior derecho. Linfonodos mediastínicos e hiliares derechos levemente aumentados de tamaño. Nódulo mediastínico anterior de naturaleza indeterminada.